TC de tórax
Hallazgos: Vía aérea principal permeable. Atelectasia parcial de los lóbulos inferiores. No se observa focos de condensación. Derrame pleural laminar derecho. No se observa nódulos pulmonares sospechosos. Vasos del mediastino de calibre conservado. Calcificaciones parietales aórticas y en troncos supraaórticos. Corazón de tamaño normal. No se observa derrame pericárdico. Prótesis valvular aórtica. Extensas calcificaciones en arterias coronarias y signos de cirugía de revascularización miocárdica. Linfonodos mediastínicos de tamaño conservado. Esqueleto torácico sin lesiones destructivas. Alambres de esternotomía continuos.
Impresión: Atelectasias bibasales. Ateromatosis aortocoronaria.